Descripción de hallazgos:
Árbol traqueo-bronquial principal permeable. No se observan imágenes de condensación. Atelectasias subsegmentarias bibasales y en lóbulo medio. Nódulo de 4 mm calcificado en el segmento anterior del lóbulo superior izquierdo, benigno. Superficies pleurales y pericardio sin alteraciones. Corazón de tamaño normal. Calcificaciones coronarias. Grandes vasos mediastínicos de calibre normal. Aorta elongada. No se observan adenopatías mediastínicas. Nódulo tiroideo izquierdo hipodenso de 8 mm. Esqueleto torácico sin lesiones traumáticas ni destructivas. Cambios degenerativos en columna dorsal. Pequeña hernia hiatal por deslizamiento.

Impresión:
Nódulo tiroideo izquierdo. Ateromatosis coronaria.